Hallazgos: Árbol traqueobronquial principal permeable. Leve engrosamiento bronquial difuso. Parénquima pulmonar sin imágenes de condensación. Pequeño nódulo pulmonar de 3 mm en lóbulo medio (imagen 177), inespecífico. No se aprecian otros nódulos mayores de 4 mm. Superficies pleurales y pericardio sin alteraciones. Corazón de tamaño normal. Grandes vasos mediastínicos de trayecto y calibre normales. No se observa linfonodos mediastínicos ni axilares aumentados de tamaño. No se aprecia lesiones óseas traumáticas ni destructivas evidentes en el esqueleto torácico. Nódulo tiroideo de 9mm en lóbulo tiroideo derecho - istmo.
Impresión diagnóstica: Pequeño nódulo tiroideo. De estimarse clínicamente necesario puede ser mejor caracterizado con ecografía.